Tomografía computada de tórax

Antecedentes clínicos:
Insuficiencia respiratoria aguda. Compromiso de conciencia.

Hallazgos:
Vía aérea central principal permeable, con escasas secreciones traqueales. Artefacto de movimiento respiratorio e hipoinsuflación. En este contexto no identifico focos de condensación ni nódulos sospechosos. Discreto engrosamiento liso septal, más evaluable hacia las bases pulmonares. Corazón aumentado de tamaño, con marcada dilatación biaurícular. Calcificaciones en vasos coronarios. Dilatación de las ramas principales de la arteria pulmonar, la rama derecha mide 39 mm y la izquierda 31 mm. El tronco a nivel de la bifurcación mide 29 mm. Aorta torácica de calibre conservado, con calcificaciones en el arco y aorta descendente. Troncos supraaórticos marcadamente elongados y con algunas calcificaciones. Leve cantidad de líquido pericárdico. Derrame pleural bilateral de leve cuantía, algo mayor a derecha, sin signos de loculación. Atelectasias bibasales asociadas al derrame. Gruesas calcificaciones pleurales a derecha hacia el aspecto anterolateral y superior y otras más finas en el aspecto basal y medial. Linfonodos mediastínicos menores de 10 mm. Esqueleto torácico sin lesiones agresivas evidentes. Tres lesiones hipodensas en cuerpos vertebrales de T7, T9 T10, evaluables parcialmente en este estudio. Imagen esclerótica en cabeza humeral izquierda, con aspecto de foco de enostosis. Cambios de aspecto edematoso de las partes blandas de la pared toracoabdominal..

Impresión diagnóstica:
Signos de congestión pulmonar. Cardiomegalia, con dilatación biatrial. Dilatación de ramas principales de la arteria pulmonar, pudieran reflejar hipertensión pulmonar. Leve derrame pleural bilateral. Ateromatosis coronaria, aórtica y de vasos supraaórticos. Calcificaciones pleurales derechas, posiblemente cicatriciales. Lesiones hipodensas en cuerpos vertebrales dorsales, no caracterizables en este estudio. Dentro de la posibilidades pudieran corresponder a hemangiomas. Cambios de aspecto edematoso la pared toracoabdominal.